Informe de TC de tórax

Descripción de hallazgos:
Examen técnicamente limitado, con buena opacificación de la arteria pulmonar hasta sus ramas segmentarias, menor opacificación distal y artefacto de movimiento respiratorio. No se observa defectos de llenado que sugieran trombos hasta el nivel segmentario. Corazón de tamaño normal, con relación VD/VI <1. Sin derrame pericárdico. El tronco de la arteria pulmonar de calibre normal, mide 26 mm de diámetro. Aorta permeable y de calibre normal. Adenopatías paratraqueal superior derecha y prevascular izquierda de 11 mm. Tráquea y bronquios principales permeables. Oclusión posiblemente mucosa de bronquios para lóbulos inferiores y de bronquios segmentarios del lóbulo superior izquierdo. Atelectasia completa de lóbulos inferiores y atelectasia parcial - condensación del lóbulo superior izquierdo. Bandas atelectásicas en el lóbulo medio. No se observa derrame pleural. Estructura ósea sin lesiones de aspecto agresivo.

Impresión diagnóstica:
Sin evidencias de tromboembolismo pulmonar. Atelectasia completa de lóbulos inferiores y parcial del lóbulo superior izquierdo, con signos de obstrucción bronquial por secreciones. Pequeñas adenopatías mediastínicas.